INFORME DE TC DE TÓRAX

DESCRIPCIÓN DE HALLAZGOS:
Estructura y mineralización ósea conservada. A nivel del arco posterior de la segunda costilla izquierda, se confirma la presencia de una lesión ósea, que mide aproximadamente 2.6 cm, presenta continuidad de las corticales y del hueso esponjoso con respecto a la costilla, sin evidencias de agresividad local, más probablemente corresponda a un osteocondroma. No observo otras lesiones óseas. Corazón y estructuras vasculares del mediastino de calibre y trayecto normal. Remanente tímico de tamaño normal. Pulmones bien expandidos, sin imágenes de consolidación ni nódulos. No observo derrame pleural ni pericárdico, tampoco adenopatías mediastínicas.

IMPRESIÓN:
Lesión de aspecto no agresiva del arco posterior de la segunda costilla izquierda, probablemente un osteocondroma.